Informe de TC de tórax
Hallazgos: Árbol tráqueo-bronquial principal permeable. Pequeñas imágenes pólipoideas en traquea que modifican su forma y ubicación tras episodio de tos, compatibles con secreciones. Grandes vasos mediastínicos de trayecto y calibre normal. Pulmones bien insuflados, sin imágenes de condensación ni nódulos. No se observa derrame pleural. No se observa linfonodos mediastínicos aumentados de tamaño. Corazón de tamaño normal.
Impresión: Examen sin hallazgos significativos.